TC DE TÓRAX

HALLAZGOS:
Vía aérea principal permeable, con algunas secreciones en la tráquea y bronquios principales. No se observa focos de condensación ni nódulos pulmonares de carácter sospechoso. Nódulos calcificados en la língula, benignos. Nódulo calcificado endovascular en la periferia del segmento basal anterior del lóbulo inferior derecho, sin significado patológico específico. Superficie pleural lisa, sin derrame. Grandes vasos mediastínicos de calibre normal. Corazón de tamaño normal, no se observa derrame pericárdico. Linfonodos hiliares y mediastínicos normales. Secuelas de fracturas costales posteriores izquierdas. No se observa lesiones óseas destructivas.

IMPRESIÓN:
Sin hallazgos patológicos.